TC de tórax
Hallazgos: Árbol tráqueo-bronquial principal permeable. Engrosamiento bronquial difuso, con algunas imágenes de impactación mucosa en los lóbulos inferiores. No se observan imágenes de condensación. Nódulos subpleurales de 4 mm en los segmentos anterior del lóbulo superior derecho y superior del lóbulo inferior ipsilateral (imagen 102 y 103 respectivamente). Tenue retículo subpleural bilateral sin hallazgos de fibrosis. Foco de aumento atenuación en vidrio esmerilado en la base hemitórax derecho con engrosamiento de las paredes de los quistes enfisematosos a este nivel. Algunas bandas parenquimatosas atelectásicas. Escasas bandas atelectásicas basales izquierdas. Atelectasias subsegmentarias del lóbulo medio y lóbulo inferior derecho. Superficies pleurales y pericardio sin alteraciones. No se observa derrame pleural. Grandes vasos mediastínicos de calibre trayecto normal. Leve dilatación del tronco de la arteria pulmonar mide 31 mm, con relación arteria pulmonar / Aorta menor a 1. Placas ateromatosas calcificadas aorto-coronarias. Adenopatía paratraqueal derecho mide 12 mm. Cambios degenerativos de la columna dorsal. Pequeños focos de enostosis en el cuerpo vertebral T10. Aerobilia. Lesión de aspecto quístico cortical renal izquierdo.
Impresión: Enfisema pulmonar moderado a severo. Leve reticulado subpleural de predominio basal bilateral inespecífico. Foco de aumento atenuación en vidrio esmerilado basal derecho que puede corresponder a un compromiso inflamatorio Nódulos pulmonares derechos de naturaleza indeterminada. Leve dilatación de la arteria pulmonar. Ateromatosis cálcica aortocoronaria.